TC DE TÓRAX
HALLAZGOS: Situs solitus atrial, bronquial y visceral. Retornos venosos pulmonares y sistémicos normales. Árbol tráqueo-bronquial principal permeable. Aorta torácica y arteria pulmonar de calibre conservados. Lesión sólida con áreas quísticas en la región posterior y medial del lóbulo inferior derecho que mide 6,8 x 6,1 x 5,4 cm, que se relaciona con el segmento basal posterior. Dicha lesión presenta pequeñas calcificaciones gruesas de predominio periférico. Su irrigación depende de una rama de mediano calibre (2,5 mm) que nace inmediatamente por encima del tronco celiaco y cruza el hiato aórtico para dirigirse a la base derecha. Esta arteria tiene dos ramas proximales (a 8 mm de su origen) que corresponden a las arterias diafragmáticas inferiores. No se observa irrigación de otras arterias sistémicas. La periferia de la lesión se relaciona directamente con ramas pulmonares del segmento basal posterior. El drenaje venoso se dirige a la vena pulmonar inferior derecha. No se observan signos de un drenaje venoso anómalo. Además se observa una comunicación entre la rama para segmento basal posterior y lateral derecho y la vena pulmonar inferior en la región proximal (comunicación arteriovenosa). No se observa derrame pleural. No se observa linfonodos mediastínicos aumentados de tamaño. Corazón de tamaño normal. Pectus excavatum que desplaza el corazón a izquierda. (Indice de Haller 6.8). En ventana ósea, no se identifican lesiones óseas infiltrativas.
IMPRESIÓN DIAGNÓSTICA: Los hallazgos descritos en la base pulmonar derecha son compatibles con secuestro pulmonar asociado a malformación congénita quística de la vía aérea. Malformación arteriovenosa en el LID. Pectus excavatum.